TC de tórax

Hallazgos:
Opacidades en vidrio esmerilado de distribución peribronquial con pequeños focos de condensación en ambos lóbulos inferiores y bandas atelectásicas que pueden corresponder a un compromiso infeccioso. No se observan nódulos pulmonares. Tráquea y bronquios permeables. Corazón levemente aumentado de tamaño. Linfonodos mediastínicos sin alteraciones..